INFORME DE TC DE TÓRAX
DESCRIPCIÓN DE HALLAZGOS: Examen técnicamente adecuado, con buena opacificación de la arteria pulmonar y sus ramas. Persiste defecto de llene endoluminal y dilatación de la arteria lobar inferior izquierda, con extensión a las ramas segmentarias, compatible con trombos. Persiste también pequeño defecto de llene filiforme en la arteria interlobar, con extensión a sus ramas segmentarias, sin dilatación de los vasos. Tronco de la arteria pulmonar de 24 mm de diámetro. Dilatación del VD, mide 48 mm de diámetro transverso, con relación VD/VI mayor a 1. Derrame pericárdico laminar. Aorta y vasos supraaórticos de calibre conservado. No se observan linfonodos mediastínicos aumentados de tamaño. Derrame pleural intercisural, en la cisura mayor derecha. Leve derrame pleural izquierdo. Árbol traqueo-bronquial principal permeable. Atelectasias en ambas bases pulmonares. El vidrio esmerilado en el lóbulo inferior izquierdo ha evolucionado a condensación. Esqueleto torácico sin lesiones traumáticas ni infiltrativas evidentes.
IMPRESIÓN: Tromboembolismo pulmonar agudo similar al estudio anterior, con signos de sobrecarga ventricular derecha y derrame pericárdico laminar. Condensación pulmonar en el LII que corresponde a hemorragia o infarto. Atelectasias bibasales. Derrame pleural intercisural derecho y leve derrame pleural izquierdo.